TC de tórax

Hallazgos:
Árbol traqueo-bronquial principal permeable. Han aparecido incontables nódulos pulmonares sólidos bilaterales de aspecto secundario, el de mayor tamaño mide 12 mm y se encuentra en el segmento anterior del lóbulo superior izquierdo. No se identifica imágenes de condensación. Superficies pleurales y pericardio sin alteraciones. Corazón de tamaño normal. Grandes vasos mediastínicos de trayecto y calibre normales. Ateromatosis calcificada aorto-coronaria. No se observan linfonodos mediastínicos aumentados de tamaño. Lesión nodular retráctil axilar derecha de 20 mm, estable. También permanece estable una imagen con densidad de partes blandas de la pared torácica paraesternal izquierda. Calcificaciones mamarias izquierdas de similares características. Ha aumentado la esclerosis del cuerpo vertebral L1, con extensión a los elementos posteriores, con aparición de lesiones osteolíticas en la apófisis transversa izquierda. Ha aparecido compromiso mixto del cuerpo vertebral L2, también con una lesión osteolítica en la plataforma superior del cuerpo vertebral. Clips metálicos en región pectoral derecha.

Impresión:
Control de cáncer de mama, con aparición de nódulos pulmonares bilaterales, compatibles con metástasis. Aparición de compromiso óseo mixto de aspecto secundario en columna lumbar. Resto del estudio sin cambios significativos.